TC de tórax
Hallazgos: Tráquea y árbol bronquial: bronquiectasias cilíndricas en el lóbulo medio, língula y segmentos basales de lóbulos inferiores. Parénquima: Nódulo subpleural en el lóbulo superior derecho de 4 mm (imagen 111). Bandas atelectásicas subsegmentarias basales bilaterales. Pleura normal. Aorta torácica de trayecto y calibre normal. Placas de ateroma en la pared aórtica y en arterias coronarias. Arteria pulmonar de calibre conservado. Corazón normal. Linfonodos hiliares y mediastínicos de tamaño normal. Esófago distendido con líquido en su interior, pared de grosor normal. Estructura ósea: leves cambios degenerativos de columna. Foco de enostosis escapular derecha. Pared torácica: Sin lesiones. Pequeñas hernias diafragmáticas posteriores con contenido adiposo.
Impresión diagnóstica: Pequeño nódulo subpleural derecho inespecífico. Bronquiectasias cilíndricas basales bilaterales. Aterosclerosis aórtica y coronaria.